Informe de TC de tórax

Descripción de hallazgos:
Vía aérea principal permeable. Adquisición en espiración. No se observa focos de condensación ni nódulos pulmonares de carácter sospechoso. Bandas atelectásicas basales izquierdas y atelectasia segmentaria basal derecha, esta última con imágenes hiperdensas de aspecto cálcico en su interior. Derrame pleural laminar bilateral. El flujo venoso del mediastino desciende a través de tributarias de la vena hemiácigos y de las venas mamarias, para desembocar a través de la vena renal izquierda en la vena cava inferior; no se observa flujo a través del catéter tunelizado entre la vena subclavia izquierda y la aurícula derecha. La vena cava superior está permeable, se contrasta por colaterales en adquisición tardía y presentaba estenosis severa previo a la desembocadura en la aurícula derecha. Gran desarrollo de colaterales venosas en la pared torácica y mediastino. Arteria pulmonar de calibre conservado. Dilatación y defecto de llene hipodenso de la rama de la arteria pulmonar para el lóbulo inferior derecho, compatible con trombo. Corazón de tamaño conservado, no se observa derrame pericárdico. Extensas calcificaciones en arterias coronarias. No se observa adenopatías. Esqueleto torácico sin lesiones de carácter agresivo, presenta alteración difusa de la densidad, compatible con nefropatía crónica.

Impresión diagnóstica:
Signos de trombosis crónica de catéter tunelizado venoso subclavio izquierdo - aurícula derecha y estenosis severa de vena cava superior. Tromboembolismo pulmonar de aspecto reciente lobar inferior derecho, sin signos de sobrecarga ventricular derecha. Ateromatosis aortocoronaria. Derrame pleural laminar bilateral.